Informe de TC de tórax

Descripción de hallazgos:
Examen con adecuada opacificación del tronco de la arteria pulmonar y sus ramas, sin identificarse defectos de llene compatibles con trombos. El tronco de la arteria pulmonar mide 29 mm. Corazón de tamaño normal, sin signos de sobrecarga del ventrículo derecho. No se observa derrame pleural ni pericárdico. No se identifican linfonodos mayores de 10 mm. Aorta y vasos arteriales supraaórticos permeables y de calibre normal. Vía aérea principal permeable. Pequeño foco de condensación en los segmentos basales posterior y lateral del lóbulo inferior izquierdo. Atelectasias subsegmentarias en lóbulos inferiores. Nódulo sólido de 5 mm en el segmento basal posterior del lóbulo inferior izquierdo (imagen 174) No se identifican lesiones óseas de aspecto agresivo. Divertículos colónicos sin signos de complicación.

Impresión diagnóstica:
Examen sin evidencia de tromboembolismo pulmonar. Pequeño foco de condensación en el lóbulo inferior izquierdo.